Informe de TC de tórax

Descripción de hallazgos:
Sospecha de tromboembolismo pulmonar. Hallazgos. Adecuado contraste de la arteria pulmonar y sus ramas. Defectos de llenado centrales y dilatación de ramas para los lóbulos superior e inferior derechos, con extensión a ramas segmentarias, compatibles con trombos. Tronco arterial pulmonar de calibre normal. Corazón de tamaño conservado, con adecuada relación entre sus cámaras. No se observa derrame pericárdico. Aorta torácica permeable y de calibre normal. Moderado derrame pleural derecho y laminar a izquierda. Atelectasia completa del lóbulo inferior derecho y de los segmentos basales posterior y lateral del lóbulo inferior izquierdo. No se observaron adenopatías. Vía aérea principal permeable. Pequeña opacidad alveolar subpleural en el segmento lateral del lóbulo medio, inespecífica. Sin lesiones óseas de carácter agresivo. Líquido laminar perihepático.

Impresión:
Tromboembolismo pulmonar lobar derecho de aspecto agudo, sin signos de sobrecarga ventricular derecha. Derrame pleural bilateral mayor a derecha. Atelectasias en lóbulos inferiores.